TC de tórax
Descripción de hallazgos: Árbol tráqueo-bronquial principal permeable. Grandes vasos mediastínicos de trayecto y calibre normal. Pulmones bien insuflados, sin imágenes de condensación. Nódulo de 3 mm. en el segmento lateral del lóbulo medio. Banda atelectasica basal derecha. No se observa derrame pleural. No se observa linfonodos mediastínicos aumentados de tamaño. Corazón de tamaño normal.
Impresión: Sin evidencias de enfermedad pulmonar difusa. Pequeño nódulo pulmonar derecho, de naturaleza indeterminada.